Informe de TC de tórax
Hallazgos: Vía aérea central permeable. Parénquima pulmonar de volumen y arquitectura conservados, no observo nódulos pulmonares sospechosos. Algunos nódulos pulmonares calcificados de aspecto residual. Corazón y vasos mediastino de calibre y trayecto normal. No observo adenopatías mediastínicas. Calcificación ateromatosa leve aórtica y de troncos supraaórticos. No hay derrame pleural ni pericárdico.
Impresión diagnóstica: Sin evidencia de diseminación torácica.